Informe de TC de tórax

Hallazgos:
Tráquea y bronquios principales permeables. Engrosamiento bronquial bilateral y secreciones endobronquiales. Leves cambios cicatriciales apicales bilaterales. Bronquiectasia aislada apical derecha. No se observan focos de condensación. Se observan al menos 10 nódulos pulmonares que miden entre 3 y 6 mm. El mayor de ellos ubicado en el segmento medial del lóbulo medio (imagen 194). Nódulo en vidrio esmerilado de 5 mm en el segmento posterior del LSD (imagen 119). Linfonodo intrapulmonar cisural izquierdo de 6 mm. Superficies pleurales lisas. No se observa derrame pleural. Corazón de tamaño normal. Grandes vasos del mediastino de calibre normal. Ateromatosis aórtica calcificada. Linfonodos mediastínicos de tamaño normal. Tenue nódulo tiroideo derecho mal definido Esqueleto torácico sin lesiones traumáticas ni destructivas.

Impresión:
Signos inflamatorios bronquiales. Nódulos pulmonares bilaterales de naturaleza indeterminada. Ateromatosis aórtica cálcica.